Tomografía computada de tórax
Hallazgos: Traquea y bronquios permeables, de calibre conservado. Parénquima pulmonar de estructura normal, sin focos de condensación ni nódulos mayores de 3 mm. Superficies pleurales normales, sin derrame. Grandes vasos del mediastino de trayecto y calibre conservado. Corazón de tamaño normal. Pericardio sin alteraciones. Linfonodos mediastínicos levemente prominentes, en particular paracardíacos y paratraqueales, sin embargo, menores de 10 mm. No se observan adenopatías supraclaviculares o axilares. No se observan lesiones óseas destructivas.
Impresión diagnóstica: Linfonodos mediastínicos levemente aumentados de tamaño.